Tomografía computada de tórax
Hallazgos: Árbol traqueo-bronquial principal permeable. Extenso foco de condensación - atelectasia que compromete el lóbulo inferior izquierdo, segmento ápico posterior de lóbulo superior izquierdo y língula, de similares características respecto estudio previo. Atelectasias subsegmentarias en el lóbulo inferior derecho Engrosamiento irregular pleural izquierdo parcheado, que se asocia a leve derrame pleural loculado, sin cambios significativos. Leve a moderado derrame pleural derecho loculado. Corazón de tamaño normal. Leve a moderado derrame pericárdico. Grandes vasos mediastínicos de trayecto y calibre normales. Adenopatías hiliar derecha y subcarinales, de hasta 14 mm y axilares derechas de hasta 15 mm, que se mantienen de similar tamaño y morfología. Conglomerado de lesiones nodulares mal definido en la mama izquierda, que realzan de medio de contraste, con edema adyacente. Dichas lesiones infiltran la pared torácica hacia los músculos pectorales, esternón y los arcos costales anteriores izquierdos adyacentes junto al mediastino anterior, pericardio , paredes de ambos ventrículos y pleura contigua. Pequeña lesión con densidad partes blandas asociada a lesión lítica en el aspecto posterior del quinto cuerpo vertebral. Resto del examen se mantiene de similares características.
Impresión: Antecedentes de cáncer de mama izquierdo con infiltración local de la pared torácica anterior izquierda, mediastino anterior, pericardio y ventrículos, asociado a metástasis ganglionares axilares y mediastínicas óseas, pleural izquierda, que se mantiene de similares características respecto estudio previo Foco de conndensación atelectásico que compromete el campo pulmonar izquierdo, sin cambios significativos Leve a moderada derrame pleural derecho loculado. .